Informe de TC de tórax
Hallazgos: Árbol traqueo-bronquial principal permeable. Pequeño foco de relleno alveolar en el segmento basal posterior izquierdo. No se observan nódulos mayores a 4 mm. Pequeñas bandas atelectasicas en el segmento medial del LM y el segmento lingular inferior de LSI Algunas retracciones de la superficie pleural del hemitórax izquierdo. Corazón de tamaño normal, pericardio fino Grandes vasos mediastínicos de trayecto y calibre normales. Linfonodos axilares bilaterales aumentados de tamaño, de hasta 10 mm. No se observan linfonodos mediastínicos ni hiliares aumentados de tamaño. Esqueleto torácico sin lesiones traumáticas ni infiltrativas evidentes. Glándula tiroides de aspecto heterogéneo, de bordes mal delimitados.
Impresión: Atelectasias subsegmentarias bilaterales. Pequeño foco de relleno alveolar basal izquierdo inespecífico.